TOMOGRAFÍA COMPUTADA DE TÓRAX

HALLAZGOS:
Examen técnicamente adecuado, con buena opacificación de la arteria pulmonar y sus ramas, las que muestran calibre normal, son permeables, sin evidencia de tromboembolismo. Corazón de tamaño normal, sin dilatación de ventrículo derecho. Calcificación en el plano valvular aórtico, arco y arterias coronarias. No hay derrame pleural ni pericárdico significativos. Tiroides difusamente aumentada de tamaño. No observo adenopatías. Traquea y vía aérea central permeables, de calibre normal. Pulmones regularmente insuflados con gruesas bandas atelectásicas en ambos lóbulos inferiores. No observo opacidades sugerentes de infarto. Pequeña bula aislada en lóbulo inferior derecho. Aorta torácica sin evidencia de hematoma mural ni disección.

IMPRESIÓN:
Examen negativo para tromboembolismo pulmonar. Ateromatosis aorto-coronaria. Bocio.